TC DE TÓRAX
DESCRIPCIÓN DE HALLAZGOS: Árbol tráqueo-bronquial principal permeable. Grandes vasos mediastínicos de trayecto y calibre normal. Pulmones bien insuflados, sin imágenes de condensación. No se observa nódulos pulmonares sospechosos. No se observa derrame pleural. Engrosamientos pleurales focales bibasales hasta de 7mm de base. No se observa linfonodos mediastínicos aumentados de tamaño. Corazón de tamaño normal. Espondilosis dorsal.
IMPRESIÓN DIAGNÓSTICA: Control Ca recto operado, sin evidencias de diseminación intratoracica de su enfermedad de base.